Descripción de hallazgos:
Adecuado contraste a nivel de arteria pulmonar y ramas segmentarias, no identificando defectos de llene sugerentes de trombos. Arteria pulmonar a nivel de la bifurcación de calibre normal, mide 27 mm. Cámaras cardiacas de tamaño normal, sin signos de sobrecarga derecha. Árbol tráqueo-bronquial principal permeable. Grandes vasos mediastínicos de trayecto y calibre normal. Pulmones bien insuflados, sin imágenes de condensación ni nódulos. No se observa derrame pleural. Tampoco se identifican adenopatías hiliares, mediastínicas ni axilares. Esqueleto torácico sin lesiones agresivas.

Impresión:
Examen negativo para tromboembolismo pulmonar.